TC de tórax
Hallazgos: Tráquea y bronquios principales permeables. No se observa imágenes de condensación ni nódulos sospechosos. Opacidad nodular subsólida de 3 mm en lóbulo superior izquierdo (imagen 128), sin cambios con respecto a estudio previo disponible de noviembre de 2015. Superficies pleurales y pericardio sin alteraciones. Corazón de tamaño conservado. Grandes vasos mediastínicos de trayecto y calibre conservados. No se observa linfonodos mediastínicos aumentados de tamaño. Esqueleto torácico sin lesiones infiltrativas evidentes. Disminución de altura del aspecto posterior del cuerpo vertebral T4 sin cambios.
Impresión diagnóstica: Control cáncer de recto, sin evidencias de diseminación torácica